Tomografía computada de tórax
Antecedentes: Inmunosupresión, meningitis por Criptococo en tratamiento. Se compara con tomografía del 9 de abril de 2019.
Descripción de hallazgos: Vía aérea principal permeable. Han disminuido significativamente las opacidades en vidrio esmerilado del lóbulo inferior izquierdo y se han resuelto las del lóbulo inferior derecho. También han disminuido de tamaño y extensión los focos de relleno alveolar periféricos del lóbulo inferior izquierdo, el de mayor tamaño nodular en el segmento basal posterior se ha cavitado, mide 20 mm y está en contacto con la superficie pleural. No se observa derrame pleural ni pericárdico. Estructuras del mediastino y adenopatías mediastínicas sin cambios significativos. No han aparecido lesiones óseas.
Impresión diagnóstica: Resolución parcial del vidrio esmerilado y los focos de condensación del lóbulo inferior izquierdo y completa en el lóbulo inferior derecho, según lo descrito. La aparición de cavitación en uno de los focos del lóbulo inferior izquierdo plantea la posibilidad de etiología fúngica.